Hallazgos:
Se observan secuelas de fractura a nivel de pared costal izquierda consolidadas. Árbol tráqueo-bronquial principal permeable. Grandes vasos mediastínicos y sus principales ramas de calibre y trayecto conservado. No observo linfonodos aumentados de tamaño a nivel mediastínico ni hiliares. No observo focos de condensación pulmonar. Pequeños nódulos pulmonares que no han variado con respecto a tomografía previa. No se observa derrame pleural ni neumotórax.

Impresión:
Nódulo de aspecto indeterminado sin cambios en relación a exámenes previos.